Tomografía computada de tórax

Descripción de hallazgos:
Árbol traqueo-bronquial principal permeable. En la periferia del segmento anterior del lóbulo superior derecho, subyacente a la región mamaria, se observan algunas opacidades pleuroparenquimatosas con aspecto de cambios post actínicos. No se identifica imágenes de condensación ni nódulos sospechosos. No se observa derrame pleural. Pericardio sin alteraciones. Corazón de tamaño normal. Grandes vasos mediastínicos de calibre y trayecto normales. Placas ateromatosas hipodensas, algunas parcialmente calcificadas en aorta y arteria subclavia izquierda. No se observa linfonodos mediastínicos, axilares ni pectorales aumentados de tamaño. No se identifican lesiones traumáticas ni infiltrativas evidentes en esqueleto torácico. Reservorio de quimioterapia en región pectoral izquierda, con extremo distal del catéter en atrio derecho. Hernia hiatal y leve dilatación esofágica. Cambios postquirúrgicos de mastectomía total derecha.

Impresión diagnóstica:
Estudio sin evidencia de diseminación torácica de primario conocido. Ateromatosis aórtica y de vasos supraaórticos. Hernia hiatal.